Antecedentes: Observación TEP. Se cuenta con Angiotac de tórax del 26 de junio de 2019. Observación colección abdominal. Antecedente de perforación colónica con micro trombosis. Colectomía total. Peritonitis fecaloideoa operada.
Hallazgos: Adecuado contraste de la arteria pulmonar y sus ramas. No se observan defectos de llene sugerentes de trombos. El tronco de la arteria pulmonar mide 28 mm. Corazón de tamaño conservado, sin signos de sobrecarga ventricular derecha. No se observa derrame pericárdico. Aorta torácica permeable y de calibre conservado. Troncos vasculares supraaórticos permeables y de configuración habitual. Leve derrame pleural bilateral, que ha disminuido significativamente. Mejor insuflación ambos lóbulos inferiores, evidenciando en control actual una imagen sugerente de condensación y opacidades en vidrio esmerilado en el lóbulo inferior izquierdo. Vía aérea principal permeable. Se ha retirado el tubo traqueal. Ya no se identifican las secreciones en bronquio fuente izquierdo. Linfonodos mediastínicos menores de 10 mm. Catéter central derecho con extremo distal en vena cava superior. Esqueleto torácico sin lesiones agresivas. Se ha retirado la sonda enteral.
Impresión: Estudio sin evidencia de tromboembolismo pulmonar. Derrame pleural bilateral leve, que ha disminuido significativamente. Ha aparecido imagen de condensación del lóbulo inferior izquierdo.